TC de tórax
Hallazgos: Tráquea y bronquios fuentes permeables, con discreto engrosamiento de las paredes bronquiales. No se observa focos de condensación. Mínimo enfisema paraseptal en lóbulos superiores. Imagen quística de 14 mm. en el lóbulo inferior derecho, posiblemente quiste enfisematoso. Múltiples pequeños nódulos pulmonares bilaterales, agrupados, algunos de ellos subpleurales, de predominio en lóbulos superiores y segmentos superiores de los lóbulos inferiores. No se observa derrame pleural. Grandes vasos mediastínicos de calibre conservado. Corazón de tamaño normal. Linfonodos supraclaviculares bilaterales, mediastínicos pre-vasculares, paratraqueales superiores e inferiores bilaterales, subaórticos, subcarinales, peri-esofágicos, retro-crurales e hiliares bilaterales aumentados de tamaño, varios de ellos con calcificaciones en “cascara de huevo” , los de mayor tamaño subcarinales de hasta 23 mm.
Impresión: Patrón nodular pulmonar bilateral de distribución peri-linfática asociado a adenopatías supraclaviculares, hiliares y mediastínicas bilaterales que pudieran corresponder a Silicosis. Leve enfisema pulmonar.